Descripción de hallazgos: Tráquea y bronquios principales permeables y de calibre normal. En el parénquima pulmonar no se observan nódulos, focos de condensación ni signos de enfermedad intersticial. En el mediastino los grandes vasos presentan configuración y calibre conservado. Corazón de tamaño normal. No se observan linfonodos hiliares o mediastínicos aumentados de tamaño. Adenopatías axilares bilaterales de hasta 1.9 cm. de diámetro.
Impresión: Adenopatías axilares. No se observan otros hallazgos: